Informe de TC de tórax

Hallazgos:
Árbol traqueobronquial principal permeable. Parénquima pulmonar parcialmente insuflado, sin nódulos o masas. Las superficies pleurales y el pericardio no muestran alteraciones. No se demostró adenopatías en el mediastino, múltiples linfonodos con calcificación puntiforme de aspecto residual. Calcificación parcial del arco aórtico. No se demostró lesiones óseas destructivas. Pequeña hernia diafragmática posteromedial izquierda, de contenido adiposo.

Impresión:
Sin evidencia de diseminación torácica. Ateromatosis cálcica aórtica.